INFORME DE TC DE TÓRAX
DESCRIPCIÓN DE HALLAZGOS: Tráquea y bronquios principales permeables. Leve engrosamiento de las paredes bronquiales. No se observa foco de consolidación. Algunas atelectasias subsegmentarias en los lóbulos inferiores. Pequeño nódulo de 2 mm en segmento apicoposterior del lóbulo superior izquierdo (Imagen 176), inespecífico. Enfisema centrolobulillar. Superficie pleural y pericárdica sin alteraciones. Corazón de tamaño normal. Ateromatosis cálcica de arterias coronarias. Grandes vasos mediastínicos de trayecto y calibre normal. Se observan placas ateromatosas parcialmente calcificadas en aorta y vasos supraaórticos. No se observan linfonodos aumentados de tamaño. Esqueleto torácico sin evidencia de lesiones traumáticas o infiltrativas. Reservorio de quimioterapia la región pectoral izquierda con extremo distal en vena cava superior.
IMPRESIÓN: Examen sin evidencia de diseminación torácica. Enfisema centrolobulillar. Ateromatosis aortocoronaria de troncos supraaórticos.